Antecedentes: Síndrome edematoso. Trombosis venosa portal. Cirrosis hepática. Enfermedad celíaca.
Hallazgos: Tráquea y bronquios permeables. No se observan focos de condensación o nódulos mayores de 3 mm. Leve derrame pleural derecho con densidad en rango líquido, sin signos de tabicación. Leve atelectasia en el lóbulo inferior en relación al derrame. Aorta torácica y arteria pulmonar de calibre conservado. Corazón aumentado de tamaño a expensas de las aurículas. Calcificaciones en el anillo de la válvula mitral. Linfonodos hiliares y mediastínicos dentro de límites normales. Bocio difuso. Estructura ósea sin lesiones.
Impresión: Leve derrame pleural derecho. Cardiomegalia. Bocio difuso.